TC DE TÓRAX

HALLAZGOS:
Examen técnicamente adecuado, con buena opacificación de la arteria pulmonar y sus ramas. No se observan defectos de llene en el árbol arterial pulmonar compatibles con trombos. Tronco de la arteria pulmonar de 26 mm de diámetro. Cámaras cardiacas de tamaño conservado, con relación VD/VI < 1. Grandes vasos mediastínicos sin alteraciones. No se observan linfonodos mediastínicos aumentados de tamaño. No se observa derrame pleural ni pericárdico. Árbol traqueo-bronquial principal permeable. Pulmones adecuadamente insuflados, sin imágenes de condensación ni nódulos. Bandas densas que retraen bronquios segmentarios ápico posterior y superior de los lóbulos superior e inferior izquierdos. Cambios degenerativos en columna vertebral. Ateromatosis aortocoronaria.

IMPRESIÓN DIAGNÓSTICA:
Examen negativo para TEP. Bandas atelectásicas subsegmentarias que retraen los bronquios subsegmentarios mencionados. Ateromatosis aortocoronaria.